TOMOGRAFÍA COMPUTADA DE TÓRAX

HALLAZGOS:
Árbol traqueo-bronquial principal permeable. Pulmones adecuadamente insuflados, sin imágenes de condensación ni nódulos. Superficies pleurales y pericardio sin alteraciones. Corazón de tamaño normal. Grandes vasos mediastínicos de trayecto y calibre normales. Linfonodo paratraqueal superior izquierdo de 9 mm de diámetro menor, sin cambios. Esqueleto torácico sin lesiones infiltrativas evidentes. Secuelas de fracturas costales posteriores izquierdas. Exostosis del primer arco costal derecho. Catéter con reservorio en región pectoral derecha y extremo distal en aurícula derecha. Línea no se visualiza la glándula tiroides. Linfonodo prevascular izquierdo de 9 mm, inespecífico. Varias imágenes hipodensas hepáticas bilaterales. Nódulos renales exofíticos, algunos hiperdensos.

IMPRESIÓN:
Examen sin evidencia de diseminación torácica de primario conocido.